Descripción de hallazgos:
Arbol tráqueo bronquial principal permeable. Se observa múltiples atelectasias subsegmentarias en ambos lóbulos inferiores y la língula. No observo áreas de condensación ni de compromiso intersticial. En el mediastino se advierte aumento del tejido adiposo con las características de una lipomatosis mediastínica, no observando adenopatías. La aorta y la arteria pulmonar tiene calibre normal, hay imágenes de stent en arterias coronarias. Corazón de tamaño conservado, no observo engrosamiento ni calcificaciones del pericardio. La fractura costal consolidada a derecha.

Impresión:
Lipomatosis mediastínica. Atelectasias subsegmentarias bibasales.